Descripción de hallazgos:
Se logra adecuado contraste a nivel de arteria pulmonar y ramas segmentarias. Se observa un defecto de llenado, sugerente de trombo, a nivel de la rama del segmento superior y segmentos basales del LID. Arteria pulmonar a nivel de la bifurcación de calibre normal, mide 21 mm. Cámaras cardiacas de tamaño normal, sin desviación de septo y con relación VD/VI menor a 1. Árbol tráqueo-bronquial principal permeable. Grandes vasos mediastínicos de trayecto y calibre normal. Pulmones bien insuflados, sin imágenes de condensación. Banda atelectásica subsegmentaria basal derecha. No se observa derrame pleural. No se observa linfonodos mediastínicos aumentados de tamaño.

Impresión:
Signos de tromboembolismo pulmonar segmentario basal derecho, sin signos de sobrecarga del ventrículo derecho. Bandas atelectásicas subsegmentarias basales derechas.